Informe de TC de tórax

Descripción de hallazgos:
Árbol traqueo-bronquial principal permeable. Escasas secreciones traqueales. Pulmones sin imágenes de condensación ni nódulos sospechosos. Fino engrosamiento del intersticio periférico en el segmento lateral del lóbulo medio, inespecífico y que no muestra cambios. Superficies pleurales y pericardio sin alteraciones. Corazón de tamaño normal. Calcificaciones en arterias coronarias. Grandes vasos mediastínicos de trayecto y calibre normales. Placas ateromatosas parcialmente calcificadas en el origen de la arteria subclavia izquierda y en aorta descendente. No se observa linfonodos mediastínicos aumentados de tamaño. Linfonodos calcificados subcarinal e hiliar izquierdo. Lesión lítica de bordes escleróticos bien definidos y densidad adiposa, ubicada en el octavo arco costal posterior derecho y que no ha variado respecto estudio del 2017. No asocia masa de partes blandas ni reacción perióstica. Pequeños nódulos tiroideos hipodensos, sin cambios

Impresión diagnóstica:
Estudio sin evidencia de diseminación torácica de primario conocido. Ateromatosis aortocoronaria y de vasos supraaórticos. Lesión ósea costal derecha de aspecto no agresivo. Dentro de las posibilidades considerar lipoma, displasia.